Tomografía computada de tórax

Descripción de hallazgos:
Vía aérea principal permeable. Secreciones en el lumen de la tráquea y bronquio fuente izquierdo. Prótesis traqueal metálica en prácticamente todos sus segmentos torácicos. Leve dilatación bronquial cilíndrica en el lóbulo inferior derecho. Atelectasia completa del lóbulo inferior izquierdo y parcial de la língula. No se observa focos de condensación. Nódulos pulmonares bilaterales sólidos de distribución aleatoria, de distintos tamaños, con mayor compromiso del lóbulo inferior derecho, los de mayor tamaño peribroncovascular de 16 mm y subpleural basal lateral de 18 mm, varios presentan realce heterogéneo, con centro hipodenso. Bandas parenquimatosas gruesas basales derechas. Derrame pleural izquierdo leve, con densidad de agua. Grandes vasos mediastínicos permeables, placas de ateroma parcialmente calcificadas parietales aórticas. El tronco pulmonar mide 31 mm. Menor calibre de la vena yugular interna izquierda, posiblemente secuela de trombosis. Corazón de tamaño normal. Calcificaciones en arterias coronarias. Tejido con densidad de partes blandas en el mediastino visceral de centro de menor densidad (promedio 33 UH), rodeando las estructuras broncovasculares, con extensión pericárdica superior y una prolongación líquida anterior al arco aórtico que alcanza el plano muscular de la pared torácica. También se observa una extensión con densidad partes blandas a la región cervical inferior izquierda, que rodea y disminuye el calibre de la AC común y contacta la región prevertebral y el borde posterior del manubrio esternal. La lesión mediastínica descrita determina leve disminución de calibre de la vena braquiocefálica derecha, de los troncos supraaórticos y de la rama derecha de la arteria pulmonar, así como de la carina y el origen de los bronquios principales. No se observa adenopatías axilares. Algunos linfonodos menos de 10 mm cervicales inferiores derecho e hiliares derechas de hasta 9 mm pero con realce heterogéneo. Adenopatías retrocrurales derechas de hasta 13 mm. Conglomerado adenopático de 10 x 31 mm en el hilio pulmonar izquierdo. Tiroides aumentada de tamaño, con nódulos bilaterales y calcificaciones. Catéter yugular derecho con extremo distal en vena cava superior. Sin lesiones óseas de carácter agresivo. Sonda enteral avanzada a abdomen. Clips quirúrgicos en pared torácica paraesternal izquierda.

Impresión:
Tejido de partes blandas en mediastino visceral, con extensión cervical izquierda, pericárdica y a pared torácica izquierda, según lo descrito, asociado a nódulos pulmonares bilaterales y adenopatías hiliares y mediastínicas, de aspecto neoplásico, entre los diagnósticos diferenciales considerar trastorno linfoproliferativo. Leve derrame pleural izquierdo. Atelectasia lóbulo inferior izquierdo. Bocio nodular. Leve dilatación de la arteria pulmonar. Ateromatosis aortocoronaria. Bronquiectasias basales derechas.